TC de tórax

Hallazgos:
Se observan al menos 20 nódulos sólidos bien definidos en ambos campos pulmonares, de distintos diámetros. Cinco de ellos de mayor tamaño se ubican en los siguientes segmentos: Apical del LSD: 36 mm. Posterior del LSD: 22 mm. Superior del LID: 18 mm. Apicosposterior del LSI: 19 mm. Superior LII: 17 mm Adenopatía hiliar derecha de 15 mm y adenopatías mediastínicas, la mayor paratraqueal derecha de 12 mm. Vasos mediastínicos de calibre conservado. Corazón de tamaño normal. No se observa derrame pericardico. No se observa derrame pleural. Estructura ósea sin hallazgos significativos.

Impresión:
Nodulos pulmonares compatibles con implantes secundarios. Adenopatias mediastinicas e hiliar derecha.